INFORME DE TC DE TÓRAX

ANTECEDENTES:
Lobectomía superior derecha por cáncer. Control. Se compara con examen de febrero de 2015.

HALLAZGOS:
Vía aérea principal permeable. Traqueocele posterolateral superior derecho. Signos de lobectomía superior derecha. No se observa focos de condensación ni nódulos pulmonares sospechosos. Pequeño nódulo calcificado de 2 mm en el segmento superior de lóbulo inferior derecho, benigno. No se observa derrame pleural. El tronco arteria pulmonar mide 29 mm. Calcificaciones parietales aórticas y en troncos supraaórticos. Corazón de tamaño normal. Calcificaciones en arterias coronarias. No se observa derrame pericárdico. Linfonodos mediastínicos de tamaño normal. Hernia hiatal por deslizamiento de contenido adiposo. Pequeño nódulo sólido suprarrenal izquierdo de 13 mm, sin cambios. Esqueleto torácico sin lesiones destructivas. Alambres de esternotomía continuos.

IMPRESIÓN:
Lobectomía superior derecha. Ateromatosis aortocoronaria y de troncos supraaórticos. Pequeño nódulo suprarrenal izquierdo estable en tamaño.